TOMOGRAFÍA COMPUTADA DE TÓRAX
DESCRIPCIÓN DE HALLAZGOS: Raíz aórtica, unión sinotubular, aorta ascendente, cayado y aorta descendente torácica de calibre y trayecto conservados. Placa ateromatosa parcialmente calcificada en el cayado. Arteria pulmonar de calibre conservado, sin defectos de llene. Troncos supraaórticos de calibre y trayecto conservado. No se evidencian colecciones ni neumo-mediastino. No se observan adenopatías mediastínicas. Cámaras cardiacas de tamaño normal. No se observa derrame pericárdico. Adecuada expansión de ambos campos pulmonares. No se observan focos de condensación ni imágenes sugerentes de contusión pulmonar. Escasas imágenes reticulares en la periferia de ambos pulmones. No se observa derrame pleural ni neumotórax. El estudio en ventana ósea no demuestra lesiones traumáticas ni destructivas. Tráquea y bronquios principales de calibre y trayecto conservados. Los cortes altos de abdomen muestran un quiste cortical de aspecto simple de 6.8 cm en el tercio medio del riñón izquierdo. Colecistectomizada con clips quirúrgico en el lecho.
IMPRESIÓN: Angio TAC sin hallazgos patológicos significativos. Leves signos de enfermedad intersticial. Quiste renal izquierdo de aspecto simple.